Informe de TC de tórax

Descripción de hallazgos:
Árbol traqueo-bronquial principal permeable. No se observan focos de condensación. Se mantienen sin cambios los nódulos descritos previamente en los segmentos; posterior del LSD, superior del LID y segmentos basales posterior y lateral del LII. No se observan nuevos nódulos de aspecto sospechoso. Cambios post quirúrgicos del lóbulo inferior izquierdo. Bandas atelectásicas bibasales. No se observa derrame pleural ni neumotórax. Corazón de tamaño normal. Pericardio sin alteraciones. Grandes vasos mediastínicos de calibre y trayecto normal. El tronco de la arteria pulmonar mide 25 mm. Linfonodos mediastínicos de tamaño y morfología conservada, sin cambios respecto a estudio previo. Leve espondilosis dorsal. No se observan lesiones óseas de aspecto agresivo. Mastectomía izquierda.

Impresión:
Control de nódulos pulmonares, estables en comparación con estudios previos.